Hallazgos: Estructura y mineralización ósea conservada. Esqueleto torácico sin lesiones destructivas ni infiltrativas evidentes. Mínima inclinación esternal. No se observa malformaciones costales. Tráquea y bronquios principales permeables. No se observan imágenes de condensación ni nódulos sospechosos. Pericardio y superficie pleural sin alteraciones. Grandes vasos mediastínicos de calibre y trayecto normales. Corazón de tamaño normal. No se observan adenopatías mediastínicas. Timo en mediastino anterior.
Impresión: Examen sin hallazgos patológicos.